Tomografía computada de tórax
Hallazgos: Árbol traqueo-bronquial principal permeable, con leve engrosamiento difuso de las paredes bronquiales, similar a estudio previo. Parénquima pulmonar sin imágenes de condensación. Pequeño nódulo de 4 mm en el segmento superior del lóbulo inferior izquierdo (imagen 93), sin cambios desde control de junio del 2015. No se observan nuevos nódulos. Tenues opacidades micronodulares centrolobulillares de los lóbulos superiores, similar a estudio previo. Corazón de tamaño normal. No se observa derrame pericárdico. Grandes vasos mediastínicos de trayecto y calibre normales. Aorta con escasas placas ateromatosas parietales. Como variante anatómica se observa origen de la arteria vertebral izquierda desde el cayado aórtico. Linfonodos paratraqueales bilaterales de hasta 9 mm, sin cambios significativos. No se observa derrame pleural. Esqueleto torácico sin lesiones óseas destructivas. Resto del examen sin cambios significativos.
Impresión: Nódulo pulmonar izquierdo de naturaleza indeterminada, sin variación significativa de tamaño respecto de controles previos (desde junio del 2015). Resto del examen sin cambios.